TC de tórax
Hallazgos: Árbol tráqueo-bronquial principal permeable. Grandes vasos mediastínicos de trayecto y calibre normal. En mediastino antero superior se observa aumento de la densidad del tejido adiposo compatible con cambios inflamatorios post quirúrgicos. No se observa linfonodos mediastínicos aumentados de tamaño. Pulmones bien insuflados. En segmento basal posterior de LID, se observa una masa de 3.7 x 2.6 cm de diámetro en el eje axial, sin cambios significativos respecto a examen previo. En segmento posterior de LSD, hacia la periferia, se observa una condensación mal definida con broncograma aéreo de aproximadamente 16 mm., también sin variaciones. En segmentos apical y apical posterior de lóbulos superiores y segmento basal lateral del lobulo inferior izquierdo se observan alguna opacidades nodulares en vidrio esmerilado de hasta 6 mm. Bronquiectasias centrales bilaterales. Leve derrame pleural izquierdo. Corazón de tamaño normal. Lesión hepática hipodensa de 6.8 cm de diámetro mayor, de aspecto quístico.
Impresión: Masa pulmonar derecha de aspecto neoplásico compatible con diagnóstico de referencia. Condensación en LSD, que puede corresponder a neoplasia vs foco neumónico en organización. Bronquiectasias centrales compatibles con enfermedad de la vía aérea. Leve derrame pleural izquierdo. Lesión hepática de aspecto quístico